Tomografía computada de tórax
Antecedentes: Cáncer renal resecado. No se cuenta con exámenes previos.
Descripción de hallazgos: Vía aérea principal permeable. Engrosamiento difuso de las paredes bronquiales. Dos nódulos sólidos de 5 y 3 mm en el segmento lateral del lóbulo medio (imágenes 179 y 172). Nódulo sólido de 3 mm en el segmento basal lateral del lóbulo inferior izquierdo (imagen 214). Pequeño nódulo de 2 mm en el mismo segmento (imagen 204). Otro nódulo de 2 mm en el segmento basal anteromedial del lóbulo inferior izquierdo (imagen 194). En el lóbulo superior izquierdo se observa al menos cuatro nódulos de hasta 4 mm (imágenes 125 y 128, 171 y 182). No se observa derrame pleural. Superficie pleural lisa. Grandes vasos del mediastino de calibre conservado. Corazón de tamaño normal, sin derrame pericárdico. No se observa adenopatías mediastínicas. Esqueleto torácico sin lesiones destructivas. Cálculos calcificados en el lumen vesicular.
Impresión: Pequeños nódulos pulmonares bilaterales de naturaleza indeterminada. Colelitiasis.